TOMOGRAFÍA COMPUTADA DE TÓRAX
ANTECEDENTES CLÍNICOS: Colección intraabdominal, colección de pared. Se cuenta con examen de diciembre de 2017.
HALLAZGOS: Vía aérea principal permeable. Traqueostomía, bien posicionada, con contenido líquido hacia proximal en la tráquea. Derrame pleural bilateral moderado, con densidad de agua, a derecha presenta contorno convexo en relación a las cisuras. Atelectasia parcial de los lóbulos inferiores, de predominio izquierdo. No se observa neumotórax. Grandes vasos mediastínicos permeables. Catéteres yugulares bilaterales, con extremos en vena cava superior. Corazón de tamaño conservado, no se observa derrame pericárdico. No se identifica adenopatías mediastínicas. Sonda enteral avanzada a abdomen. Nódulo con densidad líquido bien delimitado paravertebral izquierdo a la altura de T9, mide 32 mm y no ha variado respecto a estudio previo. Esqueleto torácico sin lesiones infiltrativas. Nódulos tiroideos bilaterales, el mayor posterior a derecha de 16 mm.
IMPRESIÓN: Derrame pleural bilateral moderado, con algunos signos de loculación a derecha. Atelectasia de los lóbulos inferiores. Nódulos tiroideos. Lesión quística paravertebral inferior izquierda, inespecífica, sin cambios.